Descripción de hallazgos:
Examen técnicamente adecuado, con buena opacificación de la arteria pulmonar. Dudoso defecto de llene central en la arteria segmentaria para el lóbulo medio. El tronco de la arteria pulmonar mide 25 mm de diámetro. Cámaras cardíacas de tamaño conservado, con relación VD/VI <1. Mínimo derrame pericárdico. Tubo traqueal con extremo distal a 13 mm de la carina, en posición baja. Árbol traqueobronquial principal permeable. Extensos focos de condensación y aumento de la atenuación en vidrio esmerilado bilaterales, de predominio difuso, con mayor compromiso de ambos lóbulos superiores y del segmento superior del lóbulo inferior izquierdo. No se observan nódulos pulmonares sospechosos. Adenopatías hiliares izquierdas de hasta 12 mm. Tiroides aumentada de tamaño, a expensas de lesiones sólido quísticas bilaterales, la de mayor tamaño mide 44 mm a derecha. Sonda de alimentación con extremo distal en el cuerpo gástrico. Catéter venoso yugular derecho con extremo distal en vena cava superior. Esqueleto torácico sin lesiones de aspecto agresivo. Hallazgos: Dudoso defecto de llene en la rama para el LM, podría corresponder a un trombo agudo o artefacto de flujo. Neumonía extensa multifocal bilateral, concordante con diagnóstico de referencia. Mínimo derrame pericárdico. Tubo traqueal en posición baja. Adenopatías mediastínicas, inespecíficas. Lesiones sólidas quísticas tiroideas, se sugiere estudio dirigido.